Hallazgos: Árbol traqueo bronquial principal permeable. No se observa focos de condensación. Nódulos pulmonares sólidos bilaterales, de distintos tamaños, el mayor de 8 mm en segmento basal posterior del lóbulo inferior derecho. No se observa derrame pleural. Grandes vasos mediastínicos de calibre y trayecto normales, con algunas placas de ateroma calcificadas aórticas. Linfonodos mediastínicos de tamaño normal. Corazón de tamaño normal. Lesión lítica asociada a componente de partes blandas en arco posterior de 9ª costilla derecha.
Impresión: Nódulos pulmonares bilaterales, posiblemente correspondan a implantes secundarios. Lesión lítica en 9ª costilla derecha de aspecto metastático. Ateromatosis cálcica aórtica.